INFORME DE TC DE TÓRAX

HALLAZGOS:
Tráquea y bronquios principales permeables. No se observa focos de condensación pulmonar. Bandas atelectásicas subsegmentarias en la base izquierda y en lóbulo medio. Nódulo sólido en el segmento basal posterior del lóbulo inferior derecho, de 5 mm (Imagen195). Superficie pleural y pericárdica sin alteraciones. Corazón de tamaño normal. Grandes vasos mediastínicos de calibre normal. No se observa linfonodos mediastínicos ni hiliares mayores de 10 mm. Leve espondilosis dorsal. No se observa lesiones óseas destructivas. Lesiones de aspecto quístico renales bilaterales.

IMPRESIÓN:
Pequeño nódulo pulmonar basal derecho, indeterminado.